HALLAZGOS:
Examen con artefacto de movimiento. Vía aérea central permeable en su porción evaluables. Diminución en número y extensión de las opacidades en vidrio esmerilado, se han resuelto las de lóbulos superiores, persistiendo algunas escasa opacidades periféricas en lóbulo medio y língula. Se han resuelto la atelectasia del lóbulo superior izquierdo e inferior derecho. Derrame pleural bilateral, moderado y de similar cuantía que en estudio previo a izquierda y laminar a derecha. No se identifica neumotórax. Corazón de tamaño normal sin signos de con sobrecarga de cavidades derechas. No se identifica derrame pericárdico. Grandes vasos mediastínicos de trayecto normal. Han aparecido defectos de llene periféricos en el árbol arterial pulmonar de arteria interlobar, lobar superior derecha con extensión a ramas segmentarias compatibles con tromboembolismo agudo. Adenopatías retrocrurales de hasta 13 mm, de leve menor tamaño. leve menor tamaño. Lesión osteolítica de aspecto no agresivo del manubrio esternal,sin cambios.

IMPRESIÓN:
Tromboembolismo pulmonar agudo, sin signos de sobrecarga cavidades derechas. Disminución en número y extensión del foco de esmerilado. Derrame pleural izquierdo de similar cuantía y disminución del derrame pleural derecho actualmente laminar. Adenopatías retrocrurales de menor tamaño.